TOMOGRAFÍA COMPUTADA DE TÓRAX

HALLAZGOS:
Estudio limitado por hipoinsuflación pulmonar. Diminución de volumen de ambos campos pulmonares, de predominio en lóbulos inferiores. Persiste el compromiso pulmonar intersticial determinado por opacidades en vidrio esmerilado difuso y densidades reticulares de predominio periférico con algunas áreas de respeto subpleural, asociado a bronquiolectasias bilaterales y abundantes bronquiectasias en lóbulo inferior izquierdo, y en menor cuantía en el lóbulo inferior derecho. Respecto al estudio previo se observan menores opacidades en vidrio esmerilado peribroncovasculares pero esto último puede estar determinado por mayor grado de insuflación. No se observa panalización ni focos de condensación. Engrosamiento septal liso bilateral. Corazón de tamaño global normal, con aparente crecimiento de cavidades izquierdas. Calcificaciones en el plano valvular aórtico y del anillo mitral. Extensas calcificaciones en vasos coronarios. Tronco de la arteria pulmonar aumentada de calibre, mide 33 mm. El resto de los vasos mediastínicos de calibre normal. Elongación y ateromatosis calcificada aórtica y de vasos supraaórticos. Adenopatías paratraqueales bajas de hasta 10 mm y otra hiliar izquierda de 14 mm en su eje menor, que no han variado significativamente. No se observa derrame pleural ni pericárdico. Hernia diafragmática posterior izquierda. Esqueleto torácico sin lesiones agresivas. Aumento de tamaño tiroideo y algunas imágenes nodulares en su espesor, con marcada prominencia del lóbulo tiroideo derecho que determina desviación de la tráquea.

IMPRESIÓN DIAGNÓSTICA:
Enfermedad pulmonar difusa, con elementos de fibrosis, indeterminada para UIP. Respecto a estudio previo no ha variado significativamente en su extensión. Engrosamiento septal, que pudiera estar en contexto de congestión pulmonar. Dilatación del tronco de la arteria pulmonar, lo que sugiere hipertensión pulmonar. Ateromatosis aórtica, coronaria y de vasos supraaórticos. Calcificaciones en los planos valvulares mitral y aórtico. Adenopatías mediastínicas. Hernia hiatal. Bocio multinodular.